Informe de TC de tórax

Descripción de hallazgos:
Árbol tráqueo-bronquial principal permeable. Presencia de traqueoceles a posterior de la traquea. Grandes vasos mediastínicos de trayecto y calibre normal. Pulmones bien insuflados, sin imágenes de condensación. Nódulo de 4 mm en segmento apicoposterior del lóbulo superior izquierdo, triangular. No se observa derrame pleural. No se observa linfonodos mediastínicos aumentados de tamaño. Corazón de tamaño normal.

Impresión diagnóstica:
Pequeño nódulo pulmonar izquierdo de naturaleza indeterminada